Descripción de hallazgos: Árbol traqueo bronquial principal permeable. Pulmones adecuadamente insuflados. Sin imágenes de condensación. Nódulo sólido de 4 mm en segmento basal posterior de lóbulo inferior (imagen 222). Opacidad pulmonar focal de 8 mm en el segmento apical del lóbulo superior derecho (imagen 76) Enfisema paraseptal apical bilateral. Algunas placas calcificadas pleurales a izquierda, asociadas a finas opacidades lineales arciformes y en vidrio esmerilado en el lóbulo inferior izquierdo. Superficie pericárdica sin alteraciones. Corazón de tamaño normal, con algunas calcificaciones en válvula aórtica. Calcificaciones en el trayecto de las arterias coronarias. Grandes vasos mediastínicos de trayecto y calibre normales. Aorta con placas de ateroma parcialmente calcificadas, así como en el origen de la arteria subclavia izquierda. Linfonodos subcarinales carinales y paraesofágicos calcificados. No se observa linfonodos aumentados de tamaño. Espondilosis dorsal. Sin signos lesiones óseas traumáticas ni infiltrativas.
Impresión: Opacidad focal y pequeño nódulo pulmonar a derecha de naturaleza indeterminada. Enfisema pulmonar. Signos de enfermedad pleuropulmonar relacionada asbesto a izquierda. Ateromatosis aortocoronaria.